Tomografía computada de tórax
Hallazgos: Árbol traqueo bronquial principal permeable. Parénquima pulmonar sin imágenes de condensación ni nódulos evidentes. Cambios post quirúrgicos de segmentectomía del LII, con bandas atelectásicas cicatriciales a este nivel. Bandas atelectásicas subsegmentarias anteriores del LSI. Corazón de tamaño normal. No se observa derrame pericárdico. Grandes vasos mediastínicos de trayecto y calibra normales. No se observa linfonodos mediastínicos aumentados de tamaño. Pequeño nódulo tiroideo hipodenso derecho de 4 mm. No se observa derrame pleural. Cambios degenerativos multisegmentarios de la columna dorsal. Múltiples focos osteoblásticos en el esqueleto torácico, especialmente en la articulación glenohumeral bilateral, sin cambios.
Impresión: Cambios post quirúrgicos de segmentectomía del LII. Resto sin variaciones significativas.